Tomografía computada de tórax
Hallazgos: Árbol traqueo-bronquial principal permeable. No se observa imágenes de condensación. Dos nódulos sólidos de 4 mm en el segmento basal anteromedial del LID (imágenes 216 y 256), sin variación respecto a estudio previo. Dos nódulos triangulares paracisurales izquierdos de 3 mm, que pueden corresponder linfonodos, sin cambios. Nódulos calcificados menores de 3 mm en el LSD (imágenes 106 y 86), benignos. Superficies pleurales y pericardio sin alteraciones. Corazón de tamaño normal. Grandes vasos mediastínicos de trayecto y calibre normales. No se observa linfonodos mediastínicos aumentados de tamaño. Algunos linfonodos hiliares bilaterales de hasta 9 mm, presentes en estudio previo. Esqueleto torácico sin lesiones traumáticas ni infiltrativas evidentes.
Impresión: Nódulos pulmonares izquierdos, sin cambios respecto a estudio previo. Pequeños linfonodos hiliares bilaterales, inespecíficos.